Tomografía computada de tórax

Antecedentes clínicos:
Baja de peso en estudio.

Descripción de hallazgos:
Tráquea y bronquios permeables, de calibre conservado. Parénquima pulmonar sin focos de condensación ni nódulos sospechosos. Superficies pleurales normales. Aorta torácica de trayecto y calibre conservado. Arteria pulmonar de calibre normal. Aterosclerosis aórtica. Corazón de tamaño normal. Calcificaciones en anillo la válvula mitral. No se observan adenopatías hiliares o mediastínicas. Linfonodos cervicales inferiores y axilares normales. Dilatación del esófago con contenido líquido y gas en su interior, Cambios degenerativos de columna dorsal.

Impresión:
Leve dilatación esofágica. Aterosclerosis aórtica.